Tomografía computada de tórax
Hallazgos: Examen técnicamente adecuado, con buena opacificación de la arteria pulmonar y sus ramas. Pequeño defecto de llene centro de la bifurcación de la rama de la arteria pulmonar para segmento basal posterior del lóbulo inferior izquierdo con extensión a ramas subsegmentarias. No identifico otros defectos de llene en el árbol arterial pulmonar. Tronco de la arteria pulmonar de 31 mm de diámetro. Cámaras cardiacas de tamaño conservado, con relación VD/VI < 1. No se observan linfonodos mediastínicos aumentados de tamaño. Tejido con densidad adiposa en mediastino anterior, puede corresponder a remanente tímico. Superficies pleurales y pericardio sin alteraciones. Árbol traqueo-bronquial principal permeable. Algunas secreciones traqueales. Pulmones sin imágenes de condensación ni nódulos sospechosos. Esqueleto torácico sin lesiones traumáticas ni infiltrativas evidentes.
Impresión diagnóstica: Tromboembolismo pulmonar segmentario basal posterior izquierdo, de aspecto reciente, sin signos de sobrecarga ventricular derecha. Leve dilatación del tronco de la arteria pulmonar.